Hallazgos:
Traquea y bronquios fuentes permeables. Menor volumen pulmonar izquierdo, con signos de lobectomía inferior. Opacidades pulmonares bilaterales de distribución paramediastinica compatibles con cambios post actínicos. Estas imagenes son mas extensas en la base pulmonar izquierda, con algunas imagenes aereas que no es posible precisar si corresponden a cavitacion o gas residual en el espacio pleural post lobectomía. Leve derrame pleural izquierdo. Grandes vasos mediastínicos de calibre conservado. Corazón de tamaño normal. Leve cantidad de líquido pericárdico. Linfonodos paratraqueales inferiores y laterales de hasta 8 mm. Hernia hiatal por deslizamiento. Clips quirúrgicos en la región hiliar izquierda. Reservorio en pared torácica anterior derecha con catéter con extremo en tronco venoso traqueo cefálico. Fractura levemente desplazada del quinto arco costal izquierdo.

Impresión:
Lobectomía inferior izquierda. Cambios post actínicos en ambos pulmones. No es posible descartar un cuadro de recidiva en la base izquierda. Leve derrame pleural izquierdo. Hernia hiatal por deslizamiento.